Tomografía computada de tórax
Descripción de hallazgos: Árbol traqueo-bronquial principal permeable, con engrosamiento difuso de las paredes bronquiales. Pulmones sin imágenes de condensación. Trazas de enfisema centrolobulillar. Persisten estables en tamaño los nódulos en vidrio esmerilado de 7 mm (imagen 80) y 8 mm (imagen 87) en el segmento apical del lóbulo superior derecho. También persisten estables en tamaño los nódulos pulmonares sólidos bilaterales, a derecha de 3 mm en el segmento apical (imagen 106) del lóbulo superior y basal anterior de 4 mm del lóbulo inferior (imagen 295), de 3 mm en el segmento basal posterior del lóbulo inferior (imagen 257 y 275); a izquierda de 4 mm en el segmento basal posterior del lóbulo inferior (imagen 207). No se observa derrame pleural ni neumotórax. Corazón de tamaño normal. No se observa derrame pericárdico. Grandes vasos mediastínicos de trayecto y calibre normales. Placas ateromatosas calcificadas aórticas y en vasos supraaórticos. No se observa linfonodos mediastínicos aumentados de tamaño. No se observa lesiones óseas infiltrativas. Glándula tiroides aumentada de tamaño en forma difusa, con algunos nódulos hipodensos.
Impresión: Nódulos pulmonares en vidrio esmerilado a derecha y sólidos bilaterales, sin cambios. Ateromatosis aórtica. Bocio nodular. Mínimo enfisema pulmonar.